TC de tórax
Descripción de hallazgos: Traquea y bronquios principales permeables. Suturas metálicas en LSD, LM, segmento anterior del LSI y lingular inferior y condensaciones asociadas en lóbulos superiores, sin cambios significativos. Derrame pleural laminar derecho y leve izquierdo. Nódulos con densidad de partes blandas pleurales, de bordes lobulados, en língula y base izquierda de mayor tamaño, el mayor basal anterior de 40 mm (medía 16 mm) Nódulo pericárdico izquierdo con calcificación puntiforme central, de mayor tamaño, mide 21 mm (medía 12 mm). Defecto de llene parcial central y dilatación, compatible con trombo de la arteria interlobar izquierda y ramas segmentarias lingulares y basales ipsilaterales, en este estudio no angiográfico. Corazón de tamaño normal. Relación VD/VI <1. Grandes vasos mediastínicos y supraaórticos de calibre y trayecto conservado. Tronco de la arteria pulmonar de calibre normal. No se observa linfonodos mediastínicos aumentados de tamaño. Pequeño nódulo hipodenso tiroideo derecho. Esqueleto torácico sin cambios.
Impresión: Signos de tromboembolismo pulmonar lobar y segmentario izquierdo de aspecto agudo, sin sobrecarga ventricular derecha. Nódulos pleurales izquierdos y pericárdico de mayor tamaño. Derrame pleural leve izquierdo y laminar derecho.